INFORME DE TC DE TÓRAX

DESCRIPCIÓN DE HALLAZGOS:
Árbol tráqueo bronquial principal permeable. No se identifica imágenes de condensación. Pequeño nódulo pulmonar sólido en el segmento anterior del lóbulo superior izquierdo, de 4 mm (imagen 140), sin cambios respecto a estudio previo. No han aparecido otros nódulos. No se identifica derrame pleural ni neumotórax. Corazón de tamaño normal. Pericardio sin alteraciones. Grandes vasos mediastínicos de trayecto y calibre normales. Escasas placas ateromatosas calcificadas en arco aórtico y aorta descendente. No se observa linfonodos mediastínicos aumentados de tamaño. Esqueleto torácico sin lesiones óseas destructivas ni infiltrativas. Leve espondilosis dorsal. Reservorio de quimioterapia en la región pectoral izquierda, con extremo distal en la vena cava superior. Pequeño nódulo tiroideo izquierdo de 5 mm. sin cambios respecto a estudio previo.

IMPRESIÓN:
Nódulo pulmonar izquierdo sin cambios significativos respecto a estudio previo. Ateromatosis aórtica. Pequeño nódulo tiroideo izquierdo, sin cambios.